Descripción de hallazgos:
Arbol traqueobronquial principal permeable. Focos de vidrio esmerilado de predominio periférico que afectan todos los lóbulos pulmonares, predominando en lóbulo inferior derecho asociados a zonas de engrosamiento intersticial determinando patrón en empedrado. El compromiso es de un 20% del parénquima aprox. No se observan nódulos pulmonares. Superficies pleurales y pericardio sin alteraciones. Corazón de tamaño normal. Grandes vasos mediastínicos de trayecto y calibre normales. No se observan linfonodos mediastínicos aumentados de tamaño. Esqueleto torácico sin lesiones.

Impresión:
Hallazgos pulmonares típicos para neumonía por COVID-19.